INFORME DE TC DE TÓRAX
DESCRIPCIÓN DE HALLAZGOS: Árbol traqueo-bronquial principal permeable. Pulmones sin imágenes de condensación. Nódulo pulmonar sólido de 4 mm en el segmento superior del LII (imagen 83, prono). Otros nódulos pulmonares bilaterales calcificados, benignos. Atelectasias subsegmentarias basales posteriores bilaterales de predominio izquierdo. Moderado enfisema paraseptal y centrolobulillar de predomino en lóbulos superiores. Superficies pleurales y pericardio sin alteraciones. Corazón de tamaño normal. Grandes vasos mediastínicos de trayecto normal, permeables. Linfonodos mediastínico paraaórtico de 8 mm e hiliar izquierdo de 10 mm. Esqueleto torácico sin lesiones traumáticas ni infiltrativas evidentes. Tiroides de tamaño normal, con múltiples nódulos de hasta 10 mm, algunos de ellos con calcificaciones. Aumento de densidad de las partes blandas cervicales anteriores pretiroideas, con algunas burbujas de gas y un drenaje con extremo submaxilar, compatible con cambios postquirúrgicos. Pequeños nódulos mamarios izquierdos de hasta 7 mm.
IMPRESIÓN DIAGNÓSTICA: Pequeño nódulo pulmonar izquierdo, inespecífico. Moderado enfisema pulmonar. Pequeña adenopatía hiliar izquierda. Nódulos tiroideos bilaterales.